INFORME DE TC DE TÓRAX

HALLAZGOS:
Árbol traqueobronquial principal permeable. Disminución del compromiso bilateral, persistiendo aéreas en vidrio esmerilado peribroncovasculares y periféricas de similar distribución del estudio previo y bandas parenquimatosas subpleurales predominantemente en bases pulmonares, asociado a leve dilatación bronquial basal mayor a izquierda. No se observa aparición de otras opacidades pulmonares. Superficies pleurales y pericardio sin alteraciones. Corazón de tamaño normal. Calcificaciones coronarias. Tronco de arteria pulmonar mide 29 mm. No se observan linfonodos mediastínicos ni hiliares mayores a 10 mm. No se observa lesiones óseas de aspecto infiltrativo. Tornillo de anclaje en cabeza humeral derecha.

IMPRESIÓN:
Control evolutivo de neumonía multifocal con reducción del compromiso parenquimatoso, persistencia de vidrio esmerilado bilateral y bandas parenquimatosas atelectásicas.